TC de tórax
Hallazgos: Tráquea y bronquios principales permeables. Respecto a estudio previo (20 de marzo) han disminuido de densidad los focos en vidrio esmerilado peribronquiales, y no se han agregado focos de consolidación. Persiste derrame pleural izquierdo de leve a moderada cuantía sin evidencias de loculación, sin variaciones respecto a control previo. No se observa neumotórax. Catéter de hemodiálisis derecho con extremo distal en vena cava superior, vía venosa izquierda con extremo distal en vena cava superior. Prótesis vascular desde arteria subclavia derecha, cursando por pared torácica derecha con leve cantidad de líquido en torno a su trayecto. Sonda enteral por esófago torácico con extremo distal dirigido al abdomen. No observo derrame pericárdico. Persisten calcificaciones aórticas y coronarias. Resto del examen sin variación significativa respecto a control previo.
Impresión: En el presente control permanece sin variación significativa el derrame pleural izquierdo asociado a atelectasia pasiva, se han resuelto parcialmente los focos en vidrio esmerilado peribronquiales.